Tomografía computada de tórax

Antecedentes:
Neumonía.

Hallazgos:
En el lóbulo inferior izquierdo se observan opacidades lineales gruesas y disminución de volumen retráctil, compatible con secuelas de una neumonía excavada previa. Foco de condensación en el segmento lateral del lóbulo medio, con pequeña área de menor densidad que sugiere necrosis. Pequeña condensación basal posterior derecha periférica. No se observan nódulos sospechosos. Superficies pleurales normales, sin derrame. Aorta y arteria pulmonar de calibre conservado. Corazón de tamaño normal. No se observan adenopatías mediastínicas. Ganglios hiliares derechos aumentados de tamaño, reactivos. Estructura ósea sin lesiones.

Impresión diagnóstica:
Condensación en el segmento lateral del lóbulo medio compatible con neumonía. Pequeño condensación periférica basal posterior derecha. Secuelas de neumonía previa del lóbulo inferior izquierdo.